Informe de TC de tórax
Descripción de hallazgos: Examen con buena opacificación de la arteria pulmonar y sus ramas. Leve artefacto de movimiento respiratorio. No se observan defectos de llene en el árbol arterial pulmonar compatibles con trombos. Tronco de la arteria pulmonar de 29 mm de diámetro. Cámaras cardiacas de tamaño conservado, con relación VD/VI < 1. Restantes vasos mediastínicos sin alteraciones. No se observan linfonodos mediastínicos aumentados de tamaño. Superficies pleurales y pericardio sin alteraciones. Árbol traqueo-bronquial principal permeable. Leve engrosamiento de las paredes bronquiales, especialmente en los lóbulos inferiores, con algunos fenómenos de impactación mucosa de la vía aérea distal y secreciones en el lumen de la tráquea. Pulmones de adecuada densidad, sin imágenes de condensación ni nódulos mayores de 3 mm. Signos de mínimo enfisema centrolobulillar derecho. Esqueleto torácico sin lesiones traumáticas ni infiltrativas evidentes.
Impresión: Examen sin evidencias de tromboembolismo pulmonar. Mínimo enfisema pulmonar.